Informe de TC de tórax

Hallazgos:
Artefacto de movimiento de lo que disminuye la sensibilidad del estudio. Examen con adecuada opacificación de la arteria pulmonar y sus ramas.Defecto de llene central en la rama para la língula, compatible con trombo de aspecto agudo, el cual se extiende hasta las ramas segmentarias de dicho lóbulo. Tronco de la arteria pulmonar, aumentado de calibre, mide 33 mm. Leve dilatación de la aorta ascendente y descendente, de hasta 42 mm. y 35 mm respectivamente. Corazón de tamaño aumentado, con relación VD/VI > 1. Grandes vasos mediastínicos de disposición normal. Defecto de llene a nivel de la vena yugular interna derecha, sugerente de corresponder a un trombo. Catéter venoso central yugular izquierdo con su extremo distal en tercio distal del tronco venoso braquiocefálico. No se observan linfonodos mediastínicos aumentados de tamaño. Pericardio sin alteraciones. Mínimo derrame pleural izquierdo. Árbol traqueo-bronquial principal permeable, identificándose algunos tapones mucosos en los bronquios segmentarios para el lóbulo inferior izquierdo. En el parénquima pulmonar se observan imágenes parchadas en vidrio esmerilado, bilaterales, de predominio hacia ambos lóbulos superiores y segmentos superiores de los lóbulos inferiores, con presencia de bronquiectasias e imágenes cistoideas en dichos focos. Esqueleto torácico sin lesiones traumáticas ni infiltrativas evidentes. Escoliosis dorso-lumbar de convexidad a izquierda.

Impresión:
Compatible con tromboembolismo pulmonar agudo en rama para la língula, con signos de sobrecarga de cavidades derechas. Trombosis de aspecto agudo de la vena yugular interna derecha Dilatación del tronco de la arteria pulmonar, que puede estar en contexto de hipertensión pulmonar. Leve dilatación de la aorta ascendente y descendente Los hallazgos descritos en relación al parénquima pulmonar, pueden estar en el contexto de un cuadro inflamatorio o infeccioso. Mínimo derrame pleural izquierdo.